Tomografía computada de tórax

Descripción de hallazgos:
Se logra adecuada representación de tronco arteria pulmonar y arteria pulmonar a este nivel segmentario. No se identifican defectos de llene compatibles con trombosis. Dilatación del tronco de la arteria pulmonar que mide 3.6 cm. Aumento del tamaño cardiaco, con aumento de la relación del ventrículo derecho ventrículo izquierdo la cual es igual a 1, observándose además reflujo de contraste hacia las venas hepáticas. Calcificaciones en la válvula mitral. Atelectasia del lóbulo inferior izquierdo, con algunos pequeños focos de relleno alveolar en el lóbulo superior izquierdo. Derrame pleural bilateral laminar a izquierda y moderado a derecha, con condensación atelectásica del parénquima pulmonar adyacente. Engrosamiento septal apical y bilateral en lóbulo superior izquierdo. Arbol tráqueo bronquial principal permeable, con tubo endotraqueal con extremo distal insinuado en bronquio fuente derecho. Linfonodos mediastínicos de tamaño conservado. Aorta torácica de calibre conservado, con calcificaciones parietales. Troncos supraaórticos permeables. Esófago con sonda en su interior. Se observa tiroides heterogénea, compatible con tiroiditis criónica.

Impresión:
Examen sin evidencias de tromboembolismo pulmonar. Signos de hipertensión pulmonar y insuficiencia cardíaca derecha. Atelectasia del lóbulo inferior izquierdo. Derrame pleural bilateral mayor a derecha. Calcificación en la válvula mitral. Algunos signos de congestión pulmonar.